TC DE TÓRAX
DESCRIPCIÓN DE HALLAZGOS: En este control se observa disminución de la condensación del lóbulo medio, el lóbulo inferior derecho y segmento posterior del lóbulo superior derecho, predominando actualmente hacia la periferia. También se observa disminución de la condensación en segmentos basales del lóbulo inferior izquierdo. Persiste cavitación en lóbulo medio, de menor tamaño. Ha disminuido el derrame pleural derecho, persiste signos de loculación y engrosamiento pleural asociado. Tubo de drenaje en región basal posterior. Se ha resuelto el leve neumotórax derecho. Nódulo calcificado izquierdo de 6mm. Grandes vasos de trayecto y calibre conservado. Ateromatosis aórtica y de arterias coronarias. Marcapaso con electrodos en ventrículo y aurícula derechos Corazón de tamaño normal. Linfonodos mediastínicos aumentados de tamaño en ubicación paratraqueal superior e inferior derechos, sin cambios con respecto examen previo Tubo de traqueostomía a 51 mm de la carina. Sonda enteral con extremo distal en cuerpo gástrico. Signos de colelitiasis.
IMPRESIÓN DIAGNÓSTICA: Disminución de los focos de condensación bilaterales Derrame pleural derecho organizado, en disminucion. Resolución del neumotórax derecho Ateromatosis aórtica y de arterias coronarias.